Informe de TC de tórax

Descripción de hallazgos:
Árbol traqueo-bronquial principal permeable. Sin imágenes de condensación. Nódulos sólidos de 3 mm en el segmento superior del LII (imagen 143, serie 1) y otros dos de 4 y 3 mm en el segmento basal lateral del mismo lóbulo (imágenes 195 y 202). Nódulor de 2 mm en el segmento lingular (imagen 153). No presentan variaciones respecto a estudio previo. Superficies pleural y pericárdica sin alteraciones. Corazón de tamaño normal. Grandes vasos mediastínicos de calibre y trayecto normales. No se observa linfonodos mediastínicos aumentados de tamaño. Esqueleto torácico sin lesiones destructivas ni infiltrativas.

Impresión diagnóstica:
Pequeños nódulos pulmonares izquierdos, estables en tamaño y número.